Tomografía computada de tórax
Hallazgos: Examen técnicamente adecuado, con buena opacificación de la arteria pulmonar y sus ramas. Se observa un defecto de llene periférico a nivel del segmento apical del lóbulo superior derecho, compatible con trombo a este nivel. Tronco de la arteria pulmonar mide 35 mm de diámetro. Prominencia de ambas arterias pulmonares interlobares. Cámaras cardiacas de tamaño aumentado, con relación VD/VI mayor a 1. Grandes vasos mediastínicos sin alteraciones. Múltiples nódulos pulmonares sólidos bilaterales, de mayor cuantía a derecha, el mayor de ellos en el segmento anterobasal derecho que mide hasta 12 mm, redondeado y de bordes definidos. Engrosamiento septal y algunos micronódulos de distribución perilinfática de predominio basal derecho que pudiesen estar en el contexto de una linfangitis carcinomatosa. Múltiples adenopatías mediastínicas prevasculares, paratraqueales superiores e inferiores, para aórticas e hiliares bilaterales de hasta 14 mm de diámetro menor. Superficies pleurales y pericardio sin alteraciones. Adenopatías retroperitoneales y retrocrurales de hasta 10 mm de diámetro menor. Múltiples lesiones escleróticas mal definidas de los cuerpos vertebrales dorsales.
Impresión diagnóstica: Signos de tromboembolismo pulmonar subsegmentario según lo descrito, con sobrecarga ventricular. Múltiples nódulos pulmonares asociado a adenopatías mediastínicas e hiliares Engrosamiento septal y micronódulos de distribución perilinfática que pueden estar en el contexto de una linfangitis carcinomatosa. Signos de hipertensión pulmonar. Lesiones escleróticas vertebrales, compatibles con implantes secundarios.